TOMOGRAFÍA COMPUTADA DE TÓRAX
DESCRIPCIÓN DE HALLAZGOS: Árbol tráqueo bronquial principal permeable. Numerosos nódulos y masas pulmonares bilaterales, la de mayor tamaño en relación al segmento superior del LII, mide aproximadamente 42 x 78 mm y contacta extensamente la pared torácica adyacente, obliterando el tejido adiposo extrapleural. Derrame pleural izquierdo leve con atelectasia pasiva basal posterior. Pericardio sin alteraciones. Numerosas adenopatías mediastínicas, la mayor en ubicación subcarinal, mide 24 mm y otra retrotraqueal. Adenopatía de 10 mm en el tejido adiposo epi pericárdico izquierdo. Extenso engrosamiento pleural de contorno nodular adyacente y craneal al arco aortico, alcanzando un espesor de 23 mm. Corazón de tamaño normal. Placas calcificadas ateromatosas de arterias coronarias y válvulas mitral y aórtica. Grandes vasos mediastínicos de calibre y trayecto conservado. Placas ateromatosas calcificadas de la pared aórtica. No se observa lesiones destructivas en el esqueleto torácico.
IMPRESIÓN: Imágenes compatibles con metástasis pulmonares y pleurales. Numerosas adenopatías mediastínicas. Derrame pleural izquierdo. Ateromatosis aorto coronaria.